HALLAZGOS: Vía aérea principal permeable. Ascenso del hemidiafragma derecho. No se observa focos de condensación. Enfisema pulmonar centrolobulillar bilateral moderado. Atelectasias bibasales. No se observa nódulos pulmonares de aspecto sospechoso. Leve derrame pleural bilateral. Grandes vasos del mediastino permeables y de calibre conservado. Catéter yugular derecho con extremo distal en vena cava superior. Corazón de tamaño normal, no se observa derrame pericárdico. Glándula tiroides pequeña. Nódulo sólido hipovascular de 10 mm infra tiroideo izquierdo. No se identifica adenopatías mediastínicas, hiliares o axilares. Secuela de fractura del quinto arco costal anterior derecho. No se observan lesiones óseas infiltrativas.
IMPRESIÓN: Leve derrame pleural bilateral. Moderado enfisema pulmonar. Nódulo infratiroideo izquierdo, inespecífico, puede corresponder a adenopatía o a glándula paratiroides aumentada de tamaño. Se sugiere complementar estudio con ultrasonido.